Hallazgos: Árbol traqueo-bronquial principal permeable. Pulmones adecuadamente insuflados, sin imágenes de condensación, derrame pleural ni neumotórax. Múltiples nódulos pulmonares bilaterales. Se observa discreto aumento de tamaño de nódulo ubicado en el segmento basal anteromedial del LII, que actualmente mide 5 mm (imagen 119) y en estudio previo medía 4 mm y de un segundo nódulo ubicado en el segmento basal lateral del LID (imagen 133) que mide 4 mm y previamente medía 3 mm. El resto de las lesiones no presentan aumento de tamaño significativo. No se observan imágenes de condensación, derrame pleural ni neumotórax. Leve enfisema centrolobulillar bilateral, sin cambios. No se observa linfonodos mediastínicos mayores de 10 mm. Corazón de tamaño normal. Vasos mediastínicos de trayecto y calibre conservado. Lesiones óseas escleróticas vertebrales y costal derecha sin cambios.
Impresión: Discreto aumento de tamaño de dos nódulos pulmonares. Resto del examen sin cambios significativos.